INFORME DE TC DE TÓRAX
DESCRIPCIÓN DE HALLAZGOS: Tráquea de calibre conservado con algunas secreciones parcialmente obstructivas a nivel de la carina. Bronquios principales de calibre conservado y permeables. Aorta, tronco de arteria pulmonar y vasos supraaórticos de calibre conservado. Linfonodos paraaórticos menores de 10 mm en el diámetro menor. Algunas placas de ateromatosis cálcica en el arco aórtico. Pequeñas áreas de enfisema paraseptal. Nódulo de 7 mm en el segmento apical del lóbulo inferior derecho. Nódulo de 3 mm en este mismo segmento. Nódulo de 3 mm en el segmento anterior del lóbulo superior izquierdo. Nódulo de 2 mm en el segmento superior del lóbulo inferior izquierdo. Pequeña área en vidrio esmerilado en el segmento posterior del lóbulo superior derecho. No se observa focos de condensación ni derrame pleural. Nódulo tiroideo izquierdo de 3.2 x 2.3 cm con extensión intratorácica. Lesión esclerótica en el manubrio esternal de 1.7 cm sin destrucción cortical ni aumento de partes blandas, de aspecto no agresivo.
IMPRESIÓN: Nódulos pulmonares bilaterales que pueden corresponder a metástasis. Leve enfisema paraseptal. Nódulo tiroideo izquierdo.